HALLAZGOS: Engrosamiento de paredes bronquiales en las regiones centrales de ambos pulmones. Granuloma calcificado en el lóbulo inferior derecho. No se observan focos de condensación ni signos de enfermedad intersticial. En la región del segmento apico posterior del lóbulo superior izquierdo se observa un engrosamiento pleural focal de 10 x 6 mm de diámetro. Ateromatosis aórtica. Linfonodos mediastínicos calcificados. Corazón de tamaño normal. No se observa linfonodos hiliares o mediastínicos aumentados de tamaño.
IMPRESIÓN DIAGNÓSTICA: Granuloma calcificado en el lóbulo inferior derecho. Engrosamiento de paredes bronquiales sugerentes de cambios inflamatorios. Engrosamiento pleural focal en el lado izquierdo, de aspecto tomográfico indeterminado y que se sugiere controlar.